INFORME DE TC DE TÓRAX
HALLAZGOS: Se obtuvo una adecuada representación de la aorta y sus ramas mediante la inyección del medio contraste endovenoso. La aorta es de calibre normal, alcanzando un calibre de 3,3 cm en la porción ascendente, 3 cm en la descendente, 2.5 a nivel de la unión tóraco abdominal. No se observa flap de disección ni signos de hematoma intra mural, tampoco hay compromiso ateromatoso significativo. Las ramas supra aórtica emergen de forma habitual, son de calibre normal, sin alteraciones parietales. No se observa adenopatías mediastínicas. La arteria pulmonar es de calibre normal, y se aprecia una adecuada permeabilidad hasta el nivel segmentario. Árbol traqueo bronquial principal permeable. A nivel de bronquios para el lóbulo medio se observa un pequeño bronquiolito y distorsión de lúmenes bronquiales, posiblemente secuelar. Parénquima pulmonar de transparencia conservada, no observo áreas de condensación nódulo ni masas pulmonares. No observo derrame pleural ni pericárdico.
IMPRESIÓN DIAGNÓSTICA: Examen sin evidencias de síndrome aórtico agudo. Distorsión de aspecto fibroso retráctil en torno a bronquio del lóbulo medio asociado a un pequeño bronquiolito a este nivel.